Tomografía computada de tórax

Hallazgos:
Vía aérea principal permeable, con algunas secreciones traqueales. Se ha retirado el tubo traqueal. Pequeños engrosamientos nodulares de la porción cartilaginosa de la tráquea, sin cambios. Opacidad parenquimatosa peribroncovascular en el segmento anterior del LSI, con retracción pleural, sin cambios. Atelectasia parcial de lóbulos inferiores, menor que en estudio previo. Engrosamiento septal liso bilateral, sin variaciones. No se observa aparición de imágenes de condensación. Leve derrame pleural bilateral, sin signos de loculación, de menor cuantía. No se observa neumotórax. Corazón aumentado de tamaño, con dilatación biauricular. No se identifica derrame pericárdico. Aorta ascendente de 40 mm, sin cambios. Ateromatosis aórtica y de vasos supraaórticos. No se observa linfonodos mediastínicos aumentados de tamaño. No se identifica lesiones óseas destructivas. Cambios postquirúrgicos de esófago-gastrectomía, con persistencia de la colección líquida heterogénea con realce periférico y drenaje en lecho quirúrgico, de menor tamaño, actualmente mide 70 mm en su eje mayor (antes 96 mm). Catéter venoso central izquierdo, con extremo distal en vena cava superior. Se han retirado los catéteres venosos centrales derechos (2). Residuos de trombo en la vena yugular interna derecha, con extensión a vena cava superior. Trayecto de esofagostomía proximal, con extremo supraclavicular izquierdo. Se ha retirado el drenaje cervical anterior.

Impresión:
Colección líquida en mediastino visceral y posterior en relación a lecho quirúrgico, según lo descrito, de menor tamaño. Leve derrame pleural bilateral, de menor cuantía. Resto del estudio sin cambios significativos.